Informe de TC de tórax

Hallazgos:
Vía venosa central yugular izquierda, con su extremo distal en al vena cava superior. Sonda enteral con su extremo distal en la vena cava superior. Aorta torácica de calibre y trayecto conservados en todos sus segmentos. Medidas de la aorta: Segmento Medida (mm) Anillo valvular aórtico 25 Porción sinusal 32 Unión sino-tubular 25 Aorta ascendente proximal 28 Aorta ascendente distal 27 Arco aórtico transverso 28 Arco aórtico distal 28 Istmo 26 Aorta descendente 27 Tronco de la arteria pulmonar de 27 mm de diámetro. Corazón de tamaño normal. Linfonodos mediastínicos de tamaño normal. Pericardio sin alteraciones. Árbol traqueo-bronquial principal permeable. Pulmones sin imágenes de condensación ni nódulos. Persisten las bronquiectasias cilíndricas en el lóbulo inferior izquierdo y segmento anterior del lóbulo superior izquierdo, sin cambios significativos. Pequeños focos en vidrio esmerilado en los lóbulos superiores, sin cambios significativos respecto al estudio previo. Persiste el moderado derrame pleural a derecha y leve a izquierda, de similar cuantía a examen previo, asociado a atelectasia lobar del LID y segmentaria de los segmentos basales posterior y lateral izquierdos. No hay signos de loculación. Material de osteosíntesis toracolumbar, sin cambios. Resto del esqueleto toráxico impresiona sin alteraciones.

Impresión diagnóstica:
Moderado derrame pleural derecho y leve a izquierda, de similar cuantia respecto a estudio previo. Atelectasia del LID y de los segmentos posterior y lateral del LII. Resto del estudio sin cambios significativos.